Tomografía computada de tórax
Antecedentes clínicos: Sospecha de tromboembolismo pulmonar.
Hallazgos: Adecuado contraste de la arteria pulmonar y sus ramas, sin identificarse defectos de llene sugerentes de trombos. Tronco de la arteria pulmonar de calibre normal, mide 25 mm. Corazón de tamaño normal. Leve derrame pericárdico. Aorta torácica de calibre conservado. No se identifica adenopatías mediastínicas, hiliares ni axilares. Derrame pleural laminar bilateral. Superficie pleural lisa. Vía aérea principal permeable. No se observa focos de condensación ni nódulos pulmonares sospechosos. Atelectasia segmentaria en el lóbulo inferior izquierdo. Esqueleto torácico sin lesiones traumáticas o infiltrativas.
Impresión: Sin evidencias de tromboembolismo pulmonar.